Descripción de hallazgos:
Árbol tráqueo-bronquial principal permeable. No se observa áreas de condensación. Nódulo subpleural en el segmento posterior del LII y pequeño nódulo de 2 mm del segmento basal posterior del lóbulo inferior derecho, sin cambios. No se identifica otros nódulos mayores de 4 mm. Superficies pleurales y pericardio sin alteraciones. Lesión quística bien delimitada, de densidad líquida homogénea en mediastino anterior de similar tamaño que estudio previo, mide 27 mm (medía 26 mm). Corazón de tamaño normal. Grandes vasos mediastínicos de trayecto y calibre normales. Tronco de la arteria pulmonar de calibre normal, mide 23 mm. Esqueleto torácico sin lesiones. Nódulo suprarrenal izquierdo y nódulo tiroideo sin cambios.

Impresión diagnóstica:
Lesión quística en mediastino anterior de aspecto no agresivo sin cambios significativos.